Informe de TC de tórax

Hallazgos:
Árbol traqueo bronquial principal permeable. Pulmones adecuadamente insuflados, sin imágenes de condensación. En el segmento apicoposterior del lóbulo superior izquierdo, se observa una opacidad nodular con calcificaciones gruesas excéntricas de 6 mm, posiblemente secuelar. Escasas opacidades reticulares intralobulillares subpleurales en el lóbulo inferior derecho. Superficies pleurales y pericardio sin alteraciones. Corazón de tamaño normal. Grandes vasos mediastínicos de trayecto y calibre normales, permeables. No se observa linfonodos mediastínicos aumentados de tamaño, hay algunos pequeños linfonodos calcificados. Hernia hiatal por deslizamiento. No se observan lesiones óseas líticas ni escleróticas.

Impresión diagnóstica:
Escasos cambios fibróticos pulmonares derechos. Hernia hiatal por deslizamiento. Resto del examen sin hallazgos de significado patológico.